TC de tórax
Hallazgos: Árbol traqueo-bronquial principal permeable. Cambios cicatriciales apicales izquierdos, probablemente postactínicos. No se observan focos de condensación ni nódulos sospechosos. Superficies pleurales y pericardio sin alteraciones. Corazón de tamaño normal. Severa ateromatosis aórtica, coronaria y de troncos supraaórticos, con oclusión de la arteria carótida común izquierda desde su origen, y múltiples placas hipodensas, irregulares, ulceradas. No se observan linfonodos mediastínicos aumentados de tamaño. Hernia diafragmática posterior derecha conteniendo tejido adiposo. Esqueleto torácico sin lesiones traumáticas ni infiltrativas evidentes.
Impresión: Severa ateromatosis aórtica, coronaria y de troncos supraaórticos, con placas de aspecto vulnerable y oclusión de la arteria carótida común izquierda desde su origen.